INFORME DE TC DE TÓRAX

HALLAZGOS:
No se demostró contacto directo del corazón, o los grandes vasos con la cara posterior del esternón, existiendo un plano de clivaje adiposo a este nivel. Corazón aumentado de tamaño, en forma global, calcificación severa de la válvula aórtica. La aorta ascendente mide 38 mm, mientras aorta descendente 24 mm. Los segmentos ascendente tubular, arco y aorta descendente no presentan calcificaciones. Como variante existe un origen conjunto del tronco innominado y la carótida común izquierda desde el arco aórtico. Arteria pulmonar de calibre normal. Tráquea y bronquios principales permeables, en la periferia del segmento lateral del LM hay un aérea bien delimitada de relleno alveolar, marginado por opacidad en vidrio esmerilado, que respecto a tomografía previa (14 de septiembre) ha disminuido levemente de tamaño. Tenues opacidades en vidrio esmerilado focal en lóbulo superior derecho, y parcheada en LID, posiblemente de origen inflamatorio o infeccioso. No se observa derrame pleural, ni pericárdico.

IMPRESIÓN DIAGNÓSTICA:
Opacidad pulmonar parenquimatosa del LM, de menor tamaño que en control previo, como primera posibilidad correspondería a un foco neumónico en evolución. Esclerosis calcificada severa de la válvula aórtica.